Informe de TC de tórax

Hallazgos:
Bronquiectasias cilíndricas del lóbulo inferior izquierdo y língula, algunas con impactación mucosa distal y leve engrosamiento concéntrico de la pared, sin cambios respecto a examen previo. Atelectasia cicatricial en el lóbulo superior izquierdo y segmento superior del lóbulo inferior izquierdo, asociadas a bronquiectasias quísticas, sin cambios significativos. Pequeños nódulos centrolobulillares periféricos del lóbulo superior e inferior izquierdo, sin variaciones significativas respecto al estudio previo. Patrón de atenuación en mosaico pulmonar bilateral, de predominio en el lóbulo inferior izquierdo, con disminución del número estructuras vasculares en las zonas de menor densidad del parénquima. Nódulos calcificados del lóbulo superior derecho, benignos y sin cambios. No se observa focos de condensación. No se identifica derrame pleural. Pericardio sin alteraciones. No se observa linfonodos mediastínicos aumentado de tamaño. Grandes vasos mediastínicos de calibre conservado. Ateromatosis cálcica de la aorta. Hernia hiatal por deslizamiento con ascenso del fondo y parte del cuerpo gástrico. Acentuada cifosis dorsal. Esqueleto torácico sin lesiones infiltrativas. Pequeños quistes hepáticos hilio renal derecho. Divertículos en colon transverso y descendente, sin signos de complicación.

Impresión:
Atelectasia cicatricial del lóbulo superior izquierdo y del segmento superior del lóbulo inferior izquierdo, de aspecto secuelar tuberculoso, sin cambios respecto a examen previo. Hernia hiatal por deslizamiento. Signos de enfermedad la vía aérea pequeña de predominio izquierdo. Ateromatosis aórtica.